HALLAZGOS:
Tráquea y bronquios principales permeables, de calibre normal. Pulmones adecuadamente insuflados. Sin condensación, nódulos, derrame pleural ni neumotórax. No se observa linfonodos mediastínicos mayores de 10 mm. Corazón aumentado de tamaño normal. Sin derrame pericárdico. Ateromatosis de vasos coronarios. Grandes vasos mediastínicos de trayecto y calibre normal. Ateromatosis aórtica y de vasos supraaórticos. Esqueleto torácico sin lesiones infiltrativas ni traumáticas evidentes.

IMPRESIÓN:
Cardiomegalia. Ateromatosis aortocoronaria y de vasos supraaórticos.